INFORME DE TC DE TÓRAX
HALLAZGOS: Se logra adecuado contraste a nivel de arteria pulmonar y ramas derecha e izquierda , sin embargo no logra se logra un adecuado contraste a las ramas segmentarias No se observan defectos de llene sugerentes de trombos. Arteria pulmonar a nivel de la bifurcación de calibre normal , mide 25 mm Cámaras cardiacas de tamaño normal, sin desviación de septo y con relación VD/VI menor a 1. Árbol tráqueo-bronquial principal permeable , pequeño traqueocele aspecto postero-lateral de 2 mm Grandes vasos mediastínicos de trayecto y calibre normal. Pulmones bien insuflados, sin imágenes de condensación ni nódulos solidos mayors a 3 mm. Opacidad en vidrio esmerilado en segmento anterior de lobulo superior derecho No se observa derrame pleural. No se observa linfonodos mediastínicos aumentados de tamaño. Via biliar extrahepática dilatada hasta 8 mm sin un factor obstructivo evidente , la que se afina a distal Esqueleto oseo con cambios degenerativos
IMPRESIÓN: Examen negativo para tromboembolismo pulmonar. Opacidad en vidrio esmerilado en LSD de carácter inespecifico , considerar etiologia infecciosa-inflamatoria Dilatacion de via biliar extrahepática sin factot obstructivo evidente , puede estar en el contecto de paciente Colecistectomizada